Tomografía computada de tórax
Hallazgos: Árbol traqueo-bronquial principal permeable. No se observan imágenes de condensación, pequeño nódulo calcificado de 3 mm en el segmento apical del lóbulo superior derecho, benignas (imagen 24). Atelectasia crónica del segmento lateral del lóbulo medio y del segmento anteromedial. Quiste del espacio aéreo de 18 mm en el segmento medial del lóbulo medio. Superficies pleurales y pericardio sin alteraciones. Corazón de tamaño normal. Grandes vasos mediastínicos de trayecto y calibre normales. La menor distancia del corazón al reborde esternal es de 3 mm. Ateromatosis del arco aórtico, de las arterias coronarias en la aorta descendente, con mínima ateromatosis de la raíz aórtica. En la aorta ascendente no se observan placas de calcio. Múltiples adenopatías paratraqueales superiores, paraaórticas, subaórticas, paratraqueales inferiores de hasta 16 mm. No se identifica múltiples adenopatías axilares izquierdas, la mayor en 16 mm. Esqueleto torácico sin lesiones agresivas. Espondilosis dorsal.
Impresión diagnóstica: Examen sin hallazgos sugerentes un compromiso infeccioso en el tórax. Bandas atelectásicas crónicas del segmento lateral del lóbulo medio y del segmento anteromedial. Adenopatías axilares izquierdas y adenopatías mediastínicas, inespecíficas. Ateromatosis aortocoronaria.